Hallazgos:
Árbol traqueo-bronquial principal permeable. Algunas secreciones bronquiales. No se observa imágenes de condensación ni nódulos sospechosos. Superficies pleurales y pericardio sin alteraciones. Corazón de tamaño normal. Grandes vasos mediastínicos de calibre y trayecto normales. Ateromatosis cálcica aórtica y de vasos coronarios. No se observa linfonodos mediastínicos ni axilares aumentados de tamaño. Hemangioma cuerpo vertebral T6. Fractura del segundo arco costal anterior derecho de aspecto secuelar. Resto de esqueleto torácico sin lesiones traumáticas ni infiltrativas evidentes. Hernias diafragmáticas posteriores bilaterales, con contenido adiposo.

Impresión diagnóstica:
Ateromatosis cálcica aortocoronaria. Resto de examen sin hallazgos patológicos.